TC DE TÓRAX

DESCRIPCIÓN DE HALLAZGOS:
Árbol tráqueo-bronquial principal permeable. Grandes vasos mediastínicos de calibre normal. Presenta como variante anatómica cayado aórtico a derecha, con nacimiento de ambas arterias carótidas de un tronco común y ausencia de arteria innominada. Arteria subclavia izquierda aberrante que nace de un divertículo de Kommerell en tercio proximal de la aorta descendente. Esto impronta el esófago en la unión de su tercio proximal con el tercio medio. Pulmones bien insuflados, sin imágenes de condensación. Varios nódulos pulmonares pequeños (a menos 10) que miden entre 2 y 5 mm, el mayor de ellos en el segmento anteromedial del lóbulo inferior izquierdo. No se observa derrame pleural. No se observa linfonodos mediastínicos aumentados de tamaño. Corazón de tamaño normal.

IMPRESIÓN DIAGNÓSTICA:
Nódulos pulmonares de naturaleza indeterminada. Arco aórtico a derecha, con arteria subclavia izquierda aberrante que nace de un divertículo de Kommerell, con impronta del esófago en su tercio proximal.